Hallazgos:
Tráquea y bronquios permeables, de calibre normal. Focos de vidrio esmerilado peribronquial y periférico de distribución parcheada, mayor en lóbulo superior izquierdo. Leve derrame pleural bilateral. Condensación atelectásica en el lóbulo inferior izquierdo asociado al derrame. Neumotórax marginal derecho. Grandes vasos de trayecto y calibre conservado. Cambios post cirugía reemplazo valvular aórtico con leve cantidad de líquido peri-protésico. Corazón de tamaño normal. Leve derrame pericárdico. En la región más alta del mediastino en relación a la anastomosis distal se observa una colección líquida de 3.2 x 4.2 cm. de diámetro, hipodensa (15 UH) cuyo volumen se estima en 13 ml, la cual se confunde con la continuidad del pericardio. Hay un tubo de drenaje en el mediastino que se encuentra adyacente a esta colección. Tubos de drenaje pleurales en la región inferior y lateral de ambos hemitórax. Suturas metálicas esternales.

Impresión:
Focos de vidrio esmerilado bilateral inespecífico que pueden corresponder a un compromiso inflamatorio. Se sugiere controlar. Leve derrame pleural bilateral y pericárdico. Cambios post quirúrgicos en la aorta ascendente. Colección líquida adyacente al arco aórtico.